Hallazgos: Situs solitus atrial bronquial y visceral. Vena cava superior derecha drenando forma habitual a aurícula derecha al igual que la vena cava inferior. Aurícula derecha de calibre normal. VD con un diámetro diastólico de 39 mm, diámetro sistólico de 27 mm, espesor de su pared libre de 8 mm (hipertrofia severa) . La fracción de eyección del VD es de 59% con un volumen de fin de diástole de 88 ml/m² (valor normal 48-87). Volumen de fin de sístole de VD 36 ml/m² (valor normal 21-30). Presenta parche parcialmente calcificado infundibular-sub anular, no aneurismático. El tracto de salida ventrículo derecho es amplio. Estenosis significativa de la válvula pulmonar con anillo pequeño, el anillo valvular pulmonar mide 21 x 12 mm, válvula pulmonar bicúspide de velos levemente engrosados no calcificados con apertura sistólica limitada. Significativa dilatación postestenotica con tronco de arteria pulmonar de 39 mm, la rama derecha 18 mm y la rama izquierda de 17 mm ambos homogéneos sin estenosis pulmonares centrales. En cuanto a ramas intrapulmonares éstas observan confluentes y permeables, observando estenosis leves en el origen de las ramas segmentarias para lóbulos superiores. Retorno venoso pulmonar a través de cuatro venas hacia la aurícula izquierda. Aurícula y VI de calibre normal, el VI presenta una fracción de eyección de 76%, con un volumen de fin de diástole de de 60 ml/m² y un volumen de fin de sístole de 14 ml/m² (en límites normales). Tracto de salida del VI es amplio. Válvula aórtica tricúspide de velos finos no calcificados de movilidad normal. Cabalgamiento de 20% de la raíz aórtica. Parche calcificado de reparación de comunicación interventricular sin comunicación residual. Diámetro de la raíz aórtica son: Anillo 20 Senos 30 Unión seno tubular 26. Origenes coronarios con rotación horaria, moderada angulación del origen del tronco izquierdo aunque no se demostró estenosis significativa, no se observan anomalías del trayecto ni fístula coronarias. Arco aórtico a izquierda con origen convencional de los troncos supraaórticos se ven permeables. No se observa coartacion. No hay colateral mayores sistémicos pulmonares. Parénquima pulmonar simétrico. La imagen de el abdomen superior muestra hígado y bazo de características normales.
Impresión: Tetralogia de Fallot operada, que muestra estenosis pulmonar significativa con anillo pulmonar pequeño. Leves estenosis pulmonares periféricas en origen de las ramas segmentarias para lóbulos superiores. Hipertrofia severa del VD, con función sistólica global conservada y mínima dilatación.